Descripción de hallazgos: Se logra adecuado contraste a nivel de arteria pulmonar y ramas segmentarias. Ocupación con trombos de arterias del segmento apical del lóbulo superior derecho , del segmento basal posterior derecho y del segmento lingular superior. Grandes vasos mediastínicos de trayecto y calibre normal.Arteria pulmonar a nivel de la bifurcación es de calibre normal, mide 25mm. Cámaras cardiacas de tamaño normal, sin desviación de septo y con relación VD/VI menor a 1. Árbol tráqueo-bronquial principal permeable. Pulmones bien insuflados, sin imágenes de condensación ni nódulos. Pequeños focos de enfisema paraseptal en lóbulo superior izquierdo. No se observa derrame pleural. No se observa linfonodos mediastínicos aumentados de tamaño.
Impresión: TEP segmentario en lóbulos superior e inferior derechos y en lingula, sin signos radiológicos de hipertensión pulmonar. Enfisema paraseptal izquierdo. NOTA: Se da aviso de inmediato a enfermera Residente de Servicio de Cirugía.